Tomografía computada de tórax
Descripción de hallazgos: Árbol tráqueo-bronquial principal permeable. Grandes vasos mediastínicos de calibre normal. Como variante anatómica, existe origen común de carótida izquierda desde tronco braquiocefálico derecho. Pulmones sin sombras de condensación ni nódulos. Pulmón izquierdo con atelectasia del lóbulo inferior Derrame pleural izquierdo de cuantía importante, mínimo derrame pleural derecho. No se observa linfonodos mediastínicos aumentados de tamaño. Corazón de tamaño aumentado a expensas de dilatación de cavidades izquierdas. Leve derrame pericárdico. Espondilosis de columna dorsal. Mastectomía bilateral. Cambios postactínicos en pared anterior de hemitórax izquierdo y en lóbulo superior ipsilateral.
Impresión: Derrame pleural izquierdo con atelectasia pasiva del lóbulo inferior ipsilateral. Derrame mínimo a derecha. Derrame pericárdico mínimo. Cardiomegalia por dilatación de cavidades izquierdas.